Tomografía computada de tórax

Hallazgos:
Árbol tráqueobronquial principal permeable. Nódulo en segmento apical-posterior del lóbulo inferior izquierdo de 13 mm, sin cambios significativos de morfología ni de tamaño. Patrón micronodular difuso, de distribución al azar en ambos pulmonares bilaterales, sin cambios significativos. No se observa lesiones pulmonares nuevas. No observo derrame pleural izquierdo. Corazón de tamaño normal. No se observa derrame pericárdico. Grandes vasos mediastínicos de trayecto y calibre normales. Placas de ateroma calcificadas en el arco aórtico y aorta descendente. Adenopatía de 12 mm paratraqueal derecha. Hernia hiatal. Persisten lesiones óseas sin cambios significativos respecto a examen anterior.

Impresión diagnóstica:
Control de neoplasia pulmonar etapa IV, que muestra estabilidad del tamaño de las lesiones pulmonares con respecto a estudio previo. Metástasis óseas, sin cambios significativos respecto a examen previo. Ateromatosis de la aorta.